Tomografía computada de tórax
Descripción de hallazgos: Vía aérea principal permeable. Leve engrosamiento difuso de las paredes bronquiales. Leve enfisema pulmonar paraseptal. No se observan focos de condensación ni nódulos pulmonares de carácter sospechoso. Derrame pleural leve a moderado bilateral, sin signos de organización. Grandes vasos mediastínicos permeables y de calibre normal, placas de ateroma parcialmente calcificadas parietales en la aorta. Corazón de tamaño conservado, no se observa derrame pericárdico. Hernia hiatal por deslizamiento. Linfonodos mediastínicos normales. Sin lesiones óseas de aspecto agresivo.
Impresión: Derrame pleural bilateral. Ateromatosis aórtica. Hernia hiatal. Enfisema pulmonar.